TC de tórax
Hallazgos: Artefacto por movimiento respiratorio. Opacificación adecuada del tronco de la arteria pulmonar y opacificación subóptima desde las ramas lobares hacia distal. En estas condiciones no se observa defectos de llene en el árbol arterial pulmonar compatibles con trombos. Tronco de la arteria pulmonar de 25 mm de diámetro. Cámaras cardiacas de tamaño conservado, con relación VD/VI < 1. Restantes vasos mediastínicos sin alteraciones. No se observa linfonodos mediastínicos aumentados de tamaño. Linfonodo calcificado axilar izquierdo. Superficies pleurales y pericardio sin alteraciones. Árbol traqueo-bronquial principal permeable. Pulmones adecuadamente insuflados, sin imágenes de condensación. Persiste imagen de nódulo pulmonar subsólido en el segmento anterior del lóbulo superior izquierdo (imagen 87), sin variaciones. Pequeño nódulo hipodenso en el lóbulo tiroideo derecho, sin cambios. Esqueleto torácico sin lesiones traumáticas ni infiltrativas evidentes
Impresión: Examen sin evidencia de tromboembolismo pulmonar y sin cambios respecto a estudio reciente.